Hallazgos: Traquea permeable, con algunas imágenes nodulares parietales subcarinales. Masa heterogénea en el lóbulo medio, con signos de invasión del mediastino (pericardio). Amputa el bronquio lobar e infiltra las paredes del bronquio lobar inferior, intermedio y superior, con compromiso de la carina, Múltiples nódulos sólidos pulmonares bilaterales de predomino derecho, de distribución al azar, asociado a marcado engrosamiento intersticial nodular bilateral y que compromete las cisuras, compatibles con compromiso secundario. Moderado derrame pleural derecho, con engrosamiento nodular. Corazón de tamaño normal. Moderado derrame pericárdico. Grandes vasos mediastínicos de calibre y trayecto normales. Leve ateromatosis aórtica cálcica. Linfonodos retrocrurales, paracardiacos, subcarinales, paratraqueales bilaterales e hiliares derechos de hasta 10 mm. Linfonodo axilar derecho de 11 mm. Esqueleto torácico sin lesiones. Pequeño nódulo tiroideo izquierdo hipodenso.
Impresión: Masa pulmonar del LM de aspecto neoplásico, con invasion mediastinica e invasion de la carina. Múltiples nódulos pulmonares sólidos bilaterales compatibles con implantes secundarios y signos de linfangitis carcinomatosa. Moderado derrame pleural derecho.